Tomografía computada de tórax
Hallazgos: Se logra adecuado contraste a nivel de arteria pulmonar y ramas segmentarias. No se observan defectos de llene sugerentes de trombos. Arteria pulmonar a nivel de la bifurcación de calibre normal. Cámaras cardiacas de tamaño normal, sin desviación de septo y con relación VD/VI menor a 1. Árbol tráqueo-bronquial principal permeable. Grandes vasos mediastínicos de trayecto y calibre normal. Engrosamiento bronquial bilateral. Pulmones bien insuflados, sin imágenes de condensación ni nódulos. Escasas opacidades en vidrio esmerilado en el lóbulo inferior derecho. No se observa derrame pleural. No se observan adenopatías mediastínicas, hiliares o parietales. Catéter venoso subclavio derecho con extremo en vena cava superior.
Impresión: Examen negativo para tromboembolismo pulmonar.